TC DE TÓRAX

DESCRIPCIÓN DE HALLAZGOS:
Examen técnicamente adecuado, con buena opacificación de la arteria pulmonar y sus ramas. No se observan defectos de llene en el árbol arterial pulmonar compatibles con trombos. Tronco de la arteria pulmonar de 29 mm de diámetro. La aorta ascendente mide 35 mm. Aumento global del tamaño cardíaco, con relación VD/VI < 1. Grandes vasos mediastínicos sin alteraciones. Ateromatosis cálcica de vasos coronarios. Adenopatías paratraqueales bajas, de hasta 16 mm Pericardio sin alteraciones. Leve derrame pleural izquierdo y laminar derecho. Árbol traqueo-bronquial principal permeable. Engrosamiento del intersticio axial y vía aérea distal de ambos lóbulos inferiores. Imágenes parchadas en vidrio esmerilado bibasales, con algunos nódulos centrolobulillares y otros nódulos de mayor tamaño, de hasta 8 mm en el segmento basal lateral del LID y de hasta 6 mm en el segmento basal posterior del LID. Bandas atelectásicas subsegmentarias bibasales. Espondilosis dorsal multisegmentaria, con calcificación del ligamento longitudinal anterior, compatible con DISH. Nódulos tiroideos bilaterales, los que se pueden caracterizar de mejor manera por ultrasonido

IMPRESIÓN DIAGNÓSTICA:
Examen sin evidencias de tromboembolismo pulmonar. Los hallazgos en el parénquima pulmonar impresionan como primera posibilidad del contexto inflamatorio-infeccioso. Se sugiere controlar. Adenopatías mediastínicas. Leve derrame pleural izquierdo y laminar derecho. Cardiomegalia Ateromatosis cálcica de vasos coronarios